Tomografía computada de tórax

Hallazgos:
Se logra adecuada opacificación del medio de contraste de arteria pulmonar y de ramas principales identificando defectos de llene compatibles con trombos en arterias segmentarias para el LSD, lóbulo medio, segmentaria basales del LID y ramas lingulares. El diametro de la arteria pulmonar es de 28 mm. La aorta descendente mide 36 mm y la descendente de 26 mm. La relación VD/VI es mayor a 1. Árbol tráqueo-bronquial principal permeable. Grandes vasos mediastínicos de trayecto y calibre normal. Foco de condensación periférico en el segmento anterior del LID Pulmones bien insuflados, banda atelectasica basal derecha. No se observa derrame pleural. No se observa linfonodos mediastínicos aumentados de tamaño. Corazón de tamaño normal.

Impresión:
Tromboembolismo pulmonar bilateral. Signos de sobrecarga ventricular derecha. Pequeño foco de condensación en el LID